TC de tórax

Hallazgos:
Vía aérea principal permeable, de calibre normal con algunas impactaciones bronquiales segmentarias en lóbulo superior izquierdo. Pulmones sin imágenes de condensación ni nódulos sospechosos. Superficies pleurales y pericardio sin alteraciones. Grandes vasos mediastínicos de trayecto y calibre normales. Algunas placas ateromatosas marginales aórticas. Corazón de tamaño normal. Múltiples linfonodos axilares, en ventana aorto pulmonar, paratraqueales y subcarinales menores a 10 mm en su diámetro menor, sin cambios respecto a examen previo. Pequeño nódulo tiroideo izquierdo de 10 mm. Esqueleto torácico sin lesiones destructivas. Focos de esclerosis en columna dorsolumbar que no estaban presente en estudio previo. Pectus excavatum.

Impresión:
Focos de esclerosis ósea que no estaban presentes en estudios previos, sospechoso de un compromiso secundario a su enfermedad. Linfonodos sin cambios de tamaño respecto a examen previo. Ateromatosis aórtica.